Informe de TC de tórax
Descripción de hallazgos: Aorta torácica de calibre y trayecto conservados en todos sus segmentos. Engrosamiento circunferencial de la pared del tronco innominado y la carotida comun izquierda en su trayecto proximal, el cual realza en fase tardia, compatible con inflamación de la pared arterial. Estos segmentos no presentan estenosis. Mala representación de la subclavia derecha distal, que a pesar de artefactos por contraste en vena subclavia impresionan como una estenosis significativa. Subclavia izquierda de calibre normal. Tronco de la arteria pulmonar de 22 mm de diámetro. No se observan linfonodos mediastínicos aumentados de tamaño. Superficies pleurales y pericardio sin alteraciones. Árbol traqueo-bronquial principal permeable. Pulmones adecuadamente insuflados, sin imágenes de condensación ni nódulos.
Impresión diagnóstica: Cambios inflamatorios de la pared vascular de troncos supraorticos proximales, sugerente de arteritis de Takayasu. Aparente estenosis de subclavia distal derecha, se sugiere corroborar con ultrasonido doppler.